Tomografía computada de tórax

Hallazgos:
Vía aérea principal permeable. No se observa focos de condensación ni nódulos pulmonares sospechosos. Pequeños granulomas calcificados pulmonares bilaterales menores de 3 mm. No se observa derrame pleural. Superficies pleurales lisas. Grandes vasos mediastínicos de trayecto conservado. Calcificaciones parietales aórticas. Dilatación sacular del aspecto lateral izquierdo del arco aórtico, de aproximadamente 5 x 23 mm. Corazón de tamaño conservado. Linfonodos mediastínicos menores de 10 mm. Linfonodo hiliar derecho de 7 mm, inespecífico. Esqueleto torácico sin lesiones destructivas. Tiroides aumentada de tamaño, con imágenes nodulares hipodensas bilaterales de hasta 10 mm en el lóbulo derecho.

Impresión diagnóstica:
Examen sin evidencias de diseminación secundaria. Ateromatosis aórtica y pequeño aneurisma sacular del arco aórtico. Bocio nodular.